Hallazgos:
Árbol tráqueo-bronquial principal permeable. Grandes vasos mediastínicos de trayecto y calibre normal. Pulmones bien insuflados, sin imágenes de condensación. Bandas atelectásicas subsegmentarias bibasales. Tres nódulos sólidos de hasta 3mm en el segmento apicoposterior del lóbulo superior izquierdo. Nódulo sólido subpleural de 4mm en el segmento posterior del lóbulo superior derecho. Nódulo sólido de 3mm en el segmento posterior basal del lóbulo inferior derecho. Varios Nódulos adosados a la pleura de menos de 3 mm. bilaterales. No se observa derrame pleural. No se demostró adenopatías. Corazón de tamaño normal. Signos de fractura antigua en arcos posteriores de costillas derechas 4° a 6°.

Impresión:
Pequeños nódulos pulmonares de naturaleza indeterminada.